Tomografía computada de tórax
Hallazgos: Tubo endotraqueal a 35 mm de la carina. Focos de condensación en lóbulos inferiores, asociado a leve derrame pleural bilateral, de mayor cuantía a derecha. Escasas bronquiectasias cilíndricas en lóbulo superior derecho. Leve enfisema paraseptal en lóbulos superiores. No se observan nódulos mayores de 3 mm. Grandes vasos de calibre conservado. La arteria pulmonar mide 28 mm, la aorta ascendente 34 mm y la descendente 28 mm. Corazón de tamaño normal. Pericardio sin alteraciones. Linfonodos mediastínicos aumentados en numero, de tamaño conservado. Estructura ósea sin alteraciones significativas. Sonda nasoenteral avanzada a abdomen.
Impresión: Focos de condensacion en ambos lobulos inferiores. Leve derrame pleural bilateral. Bronquiectasias cilindricas en lobulo superior derecho. Leve enfisema pulmonar.